Tomografía computada de tórax
Antecedentes: Sepsis de foco respiratorio.
Hallazgos: Tráquea y bronquios permeables. Derrame pleural bilateral mayor a derecha, sin signos de tabicación Focos de condensación parcheados bilaterales, más destacados en el pulmón derecho. Extensas opacidades en vidrio esmerilado bilateral, con engrosamiento intralobulillar y de septos interlobulillares, de ubicación central y periférica. Aorta torácica de trayecto y calibre conservado. Escasas placas de calcio la pared aórtica y arterias coronarias. Corazón aumentado de tamaño. Leve cantidad líquido pericárdico. Vía venosa con extremo en aurícula derecha. No se observan adenopatías hiliares o mediastínicas. Estructura ósea sin lesiones destructivas aumento difuso de densidad ósea con aspecto de hiperparatiroidismo. Nódulos de Schmorrl en columna dorsal.
Impresión diagnóstica: Focos de condensación bilaterales que impresionan corresponder a neumonía multifocal. Las opacidades en vidrio esmerilado pueden estar en contexto de congestión o edema inflamatorio. Derrame pleural bilateral mayor a derecha. Signos de edema intersticial.